Informe de TC de tórax

Hallazgos:
Arbol traqueo bronquial principal permeable. No se observan focos de condensación, derrame pleural ni neumotórax. En particular no se observa nódulos pulmonares sospechosos. Corazón de tamaño normal. No se observa derrame pericárdico. Grandes vasos mediastínicos de calibre y trayecto normal. La aorta ascendente mide 25 mm y el tronco de la arteria pulmonar mide 23 mm. No se observa linfonodos mediastínicos aumentados de tamaño. No se observan lesiones óseas a nivel del esqueleto torácico.

Impresión:
Examen sin hallazgos significativos.